INFORME DE TC DE TÓRAX
DESCRIPCIÓN DE HALLAZGOS: Aumento de grosor de las paredes de la tráquea y bronquios principales, lo que condiciona disminución de calibre del lumen del lobulo inferior derecho. Impactación mucosa de varios bronquios segmentarios y subsegmentarios del lobulo inferior derecho y en menor numero en lobulo inferior izquierdo. Patron micronodular de distribución perilinfática en ambos pulmones, con mayor compromiso de los sectores posteriores, sin predominio en el eje cráneo caudal. Numerosos nódulos pulmonares menores de 10 mm, algunos de bordes espiculados mal definidos. Grandes vasos mediastínicos de calibre normal. Elongación de la aorta descendente. Calcificaciones parietales aorticas. Enfisema pulmonar paraseptal en los lobulos superiores e infiltrado reticular bibasal. No se observa derrame pleural. Linfonodos mediastínicos aumentados de tamaño y la mayoría calcificados. Cámaras cardiacas de tamaño normal. Enfermedad degenerativa de la columna vertebral dorsal. Quiste hepático simple del segmento VII. Colelitiasis.
IMPRESIÓN: Patrón micronodular de distribución perilinfática asociado a adenopatías mediastinicas calcificadas. Los diagnosticos diferenciales incluyen neumoconiosis (silicosis) vs Sarcoidosis. Enfisema pulmonar paraseptal . Aumento de grosor de las paredes traqueales y bronquiales, con impactación mucosa en los lóbulos inferiores, sugerente de cuadro infeccioso de la via aérea. Quiste hepático simple. Colelitiasis.